TC de tórax
Hallazgos: Vía aérea principal permeable. No se observa focos de condensación ni nódulos pulmonares sospechosos. Superficie pleural lisa, no se observa derrame ni neumotórax. Grandes vasos mediastínicos de calibre normal. Corazón de tamaño normal, no se observa derrame pericárdico. Linfonodos hiliares y mediastínicos normales. En ventana ósea, no se observa fracturas ni lesiones óseas infiltrativas.
Impresión: Sin hallazgos patológicos.